Tomografía computada de tórax

Hallazgos:
Árbol traqueo-bronquial principal permeable. Han aumentado en número y tamaño los nódulos y masas pulmonares bilaterales, a modo de ejemplo el de mayor tamaño en el lóbulo inferior izquierdo, mide 39 mm de diámetro, previamente 16 mm (imagen 231) y en la língula de 11 mm previamente medía 2 mm (imagen 203). Superficies pleurales y pericardio sin alteraciones. Corazón de tamaño normal. Ateromatosis cálcica coronaria. Aorta y cava permeables de calibre y trayecto habitual. Placas calcificadas y no calcificadas aorticas. Persiste falta de representación de la vena yugular interna y braquiocefálica izquierda, compatible con trombosis antigua. No se identifica linfonodos mediastínicos aumentados de tamaño. Esqueleto torácico sin lesiones infiltrativas. Reservorio de quimioterapia en zona pectoral derecha con catéter con extremo distal en vena cava superior. Nódulo tiroideo izquierdo sin variación.

Impresión diagnóstica:
Implantes secundarios de mayor tamaño y número respecto a estudio previo. Ateromatosis aorto-coronaria. Trombosis crónica de la vena yugular interna y braquio-cefálica izquierdas. Nódulo tiroideo izquierdo.